INFORME DE TC DE TÓRAX

HALLAZGOS:
Árbol traqueo bronquial principal permeable. Leve engrosamiento de las paredes bronquiales para los segmentos del lóbulo inferior derecho, con algunas imputaciones mucosas. No observo focos de condensación. Bandas atelectásicas bibasales. Nódulo paracisural basal derecho, de morfología triangular (imagen 140), el cual mide 5 mm sugerente de un linfonodo intrapulmonar. No se observa derrame pleural. Corazón de tamaño normal. No se observa derrame pericárdico. Grandes vasos mediastínicos de trayecto y calibre conservado. Ateromatosis aortica y de vasos supra aórticos. No se observan linfonodos mediastínicos aumentados de tamaño. Esqueleto óseo torácico, sin evidencias de lesiones traumáticas ni destructivas. Esófago con sonda enteral, cuyo extremo distal se encuentra en cuerpo gástrico. Glándula tiroides impresiona de tamaño aumentado en forma difusa.

IMPRESIÓN DIAGNÓSTICA:
Sin evidencia de lesión de aspecto neoplásico intratorácica. Bocio leve.